Tomografía computada de tórax

Hallazgos:
Tráquea permeable y bronquios permeables. Pequeño traqueocele de 7 mm en el aspecto posterolateral derecho de la tráquea, no complicado. Engrosamiento bronquial, asociado a bronquiectasias varicosas en el lóbulo superior derecho y segmento superior del LII. Atelectasia combinada de LM y LID, con numerosas bronquiectasias agrupadas. Trazos de enfisema centrolobulillar en el lóbulo superior derecho. Patrón de atenuación en mosaico en zonas de bronquiectasias Nódulo pulmonar poligonal en segmento apical de lóbulo superior derecho de 6 mm (32), con aspecto de linfonodo intrapulmonar y otro nódulo redondeado de 4 mm (95) en el mismo segmento, un nódulo de 4 mm en el segmento anterior del lóbulo superior izquierdo (111), 2 nódulos de 4 mm (116 y 147) en el segmento superior del lóbulo inferior izquierdo. Banda atelectásica en el segmento lingular inferior. Superficies pleurales y pericardio sin alteraciones. Corazón de tamaño normal. Grandes vasos mediastínicos de calibre y trayecto conservado. Algunas calcificaciones parietales del arco aórtico. No se observa linfonodos mediastinicos aumentados de tamaño. Gran hernia hiatal, con ascenso del fundo gástrico al tórax, sin signos de complicación. Nódulo sólido mamario derecho de 11 mm. Esqueleto torácico sin lesiones traumáticas ni infiltrativas evidentes.

Impresión:
Bronquiectasias varicosas del lóbulo superior derecho. Signos de bronquiolitis constrictiva. Atelectasia cicatricial del LM y LID Nódulos pulmonares de naturaleza indeterminada. Hernia hiatal no complicada. Nódulo sólido mamario derecho.